Tomografía computada de tórax
Hallazgos: Árbol traqueo-bronquial principal permeable, con escasas secreciones traqueales. Atelectasias subsegmentarias basales derechas. No se observa imágenes de condensación ni nódulos sospechosos. Leve fibrosis paramediastínica en el campo pulmonar derecho. No se observa derrame pleural. El pericardio aparece levemente engrosado y captante de contraste en forma difusa, presentando finas calcificaciones en pericardio parietal hacía anterior, lo que se asocia a leve derrame de distribución relativamente uniforme, que alcanza un espesor de 10 mm. Corazón de tamaño normal. Calcificaciones coronarias Aorta y arteria pulmonar de calibre normal. Placas calcificadas de la pared aórtica que predominan en el segmento ascendente, arco y origen de los troncos supraaórticos. Mínima calcificación valvular aórtica y del aspecto medial del anillo mitral. No se identifican adenopatías mediastínicas ni hiliares. Ganglio densamente calcificado, de aspecto residual, anterior al tronco venoso izquierdo. Esqueleto torácico sin lesiones traumáticas ni infiltrativas evidentes. Tiroides aumentada de tamaño a expensas de un nódulo parcialmente calcificado del lóbulo derecho, que mide aproximadamente 20 mm.
Impresión: Leve derrame pericardico, asociado a engrosamiento y fina calcificación lo que sugiere cambios inflamatorios crónicos. Calcificación parietal aórtica de extensión y distribución atípicas, asociada a leve calcificación valvular y coronaria, plantea cambios post radioterapia. Nódulo tiroideo que se sugiere caracterizar con ultrasonido.